TC de tórax

Hallazgos:
Árbol traqueo-bronquial principal permeable. Pulmones sin imágenes de condensación. Nódulo pulmonar subsólido de 6mm (imagen 68) en segmento apicoposterior del lóbulo superior izquierdo, que contacta la cisura, inespecífico. Dos pequeños nódulos de 2 mm en los segmentos anterior del lóbulo superior y basal posterior del lóbulo inferior a derecha, de aspecto no agresivo. Superficies pleurales y pericardio sin alteraciones. Corazón de tamaño normal. Grandes vasos mediastínicos de trayecto y calibre normales. No se observan linfonodos mediastínicos aumentados de tamaño. Esqueleto torácico sin lesiones.

Impresión diagnóstica:
Examen sin hallazgos significativos.